Descripción de hallazgos:
Árbol tráqueo-bronquial principal permeable. Volumen pulmonar conservado. El parénquima pulmonar presenta un patrón reticular subpleural bilateral, asociado a bronquiolectasias por tracción, sin vidrio esmerilado ni panalización. No se observan nódulos. No se observa derrame pleural. No se observa linfonodos mediastínicos aumentados de tamaño. Corazón aumentado de tamaño, principalmente a expensas de cámaras derechas. Ateromatosis mixta de la aorta. Aumento de calibre de la arteria pulmonar, mide 31 mm aprox.

Impresión:
Enfermedad pulmonar intersticial, sin elementos categóricos de fibrosis ni de otra entidad específica. Signos de sobrecarga ventricular derecha. Cardiomegalia. Ateromatosis aórtica.